TC de tórax

Descripción de hallazgos:
Árbol tráqueo-bronquial principal permeable. No se observa imágenes de condensación. Atelectasia subsegmentarias basal derecha y en el lóbulo medio. Pequeño nódulo de 3 mm en el segmento basal posterior del lóbulo inferior derecho (imagen 186), sin cambios respecto a estudio previo. No han aparecido otros nódulos. Superficies pleurales y pericardio sin alteraciones. No se observa derrame. Corazón de tamaño normal. Grandes vasos mediastínicos de trayecto y calibre conservado. Reservorio de quimioterapia en tejido celular subcutáneo en la región supraclavicular derecha, con extremo distal en vena cava superior. No se observa linfonodos mediastínicos, supraclaviculares ni axilares aumentados de tamaño. No se observa lesiones óseas destructivas. Nódulos tiroideos bilaterales, sin cambios.

Impresión:
Pequeño nódulo pulmonar basal derecho, sin cambios respecto a estudio previo. Nódulos tiroideos, sin cambios.